Informe de TC de tórax

Descripción de hallazgos:
Árbol traqueo-bronquial principal permeable. No se observan focos de condensación. Opacidades lineales peribroncovasculares bibasales mediales de aspecto secuelar post tratamiento. No se identifican nódulos pulmonares mayores a 5 mm. Enfisema pulmonar paraseptal leve. No se observa derrame pleural. Corazón de tamaño normal, con calcificaciones coronarias en descendente anterior. Superficie pericárdica sin alteraciones. Signos de trombosis crónica de venas yugular interna y braquiocefálica izquierdas. Tronco de la arteria pulmonar mide 20 mm. Tenue ateromatosis aórtica. No se observa linfonodos mediastínicos aumentados de tamaño. Estomago con ascenso al hemitórax derecho posterior, con anastomosis esófago-gástrica amplia. No se observa colecciones ni nódulos adyacentes. Esqueleto torácico sin lesiones traumáticas ni destructivas.

Impresión diagnóstica:
Examen sin evidencia de diseminación intratorácica. Enfisema pulmonar. Ateromatosis aorto-coronaria.